HALLAZGOS: Árbol traqueo-bronquial principal permeable. Pulmones adecuadamente insuflados. Extensa condensación del lóbulo inferior derecho, asociado a broncograma aéreo, y extensión hacia segmento posterior del lóbulo superior derecho Áreas adyacentes al foco de condensación con aumento de la densidad en vidrio esmerilado y engrosamiento de los septos intrarlobulillares. A nivel de ambos lobulos superiores y en la porción visible del segmento basal anterior del LID se observa engrosamiento de los septos interlobulillares de paredes lisas. Derrame pleural laminar derecho. Corazón de tamaño normal. Grandes vasos mediastínicos de trayecto y calibre normales. Adenopatías mediastínicas hasta 12.5mm precarinales y pretraquealesinferiores . Esqueleto torácico sin lesiones traumáticas ni infiltrativas evidentes. Dudoso engrosamiento de las paredes del fondo gastrico
IMPRESIÓN DIAGNÓSTICA: Condensación del lóbulo inferior derecho Engrosamiento de los septos interlobulillares a nivel de ambos lóbulos superiores y la porción visible del lóbulo inferior derecho hallazgos que plantean dentro de su diagnostico diferencial edema versus linfangitis carcinomatosa. Se sugiere correlacionar con antecedentes clínicos y eventual control con TAC post tratamiento. Adenopatías mediastínicas. Dudoso engrosamiento parietal del fondo gástrico que se sugiere evaluar en forma dirigida.